Tomografía computada de tórax

Descripción de hallazgos:
Adecuada opacificación de la arteria pulmonar y de sus ramas, sin identificar defectos de llene en el árbol arterial pulmonar sugerentes de trombos. Tronco pulmonar mide 28 mm de diámetro. Corazón de tamaño normal, sin signos sobrecarga ventricular derecha. Calcificaciones coronarias. Pericardio fino, sin derrame. No observo derrame pleural. Aorta torácica elongada y de calibre normal, con leve ateromatosis mixta. Troncos vasculares supraaórticos elongados y con algunas calcificaciones parietales. Disminución de calibre de la vena yugular izquierda en su tercio distal en coinrexto de trombosis crónica ya conocida, no contrastada en este estudio de vasos pulmonares. Vía aérea central principal permeable. Retículo subpleural bilateral asociado a densidades lineales periféricas y vidrio esmerilado, sin claro predominio ápico basal, siendo algo mayores en la periferia del lóbulo medio y língula inferior y hacia aspecto lateral del lóbulo inferior izquierdo. Se asocian a bronquiectasias cilíndricas, bronquiolectasias y quistes subpleurales mayores en lóbulo medio y segmentos basales posteriores bilaterales y anteromedial del lóbulo inferior izquierdo. No se observa panalización. No se aprecian focos de condensación ni nódulos sospechosos. Linfonodos mediastínicos menores de 10 mm. Esqueleto tóracico sin lesiones traumáticas ni destructivas. Fusión de los cuerpos vertebrales de T5-T6, de aspecto congénito. Hernia hiatal por deslizamiento. Nódulo tiroideo izquierdo. Calcificaciones mamarias bilaterales. Algunos signos de daño hepático crónico y adenopatías perigástricas de hasta 17 mm.

Impresión:
Estudio sin evidencia de tromboembolismo pulmonar. Signos de trombosis crónica de la vena yugular izquierda, ya conocida. Compromiso pulmonar intersticial bilateral con elementos de fibrosis, sin patrón característico y de extensión limitada. Ateromatosis aórtica, coronaria y de vasos supraaórticos. Hernia hiatal. Nódulo tiroideo izquierdo. Adenopatías perigástricas y signos de daño hepático crónico.